Informe de TC de tórax

Hallazgos:
Leve artefacto de movimiento respiratorio, que degrada la calidad de la imagen. Buena opacificación de la arteria pulmonar y sus ramas principales. Defecto de llene endovascular central y dilatación en ramas para los segmentos basal posterior y basal anteromedial del lóbulo inferior izquierdo, compatibles con trombos. Tronco de la arteria pulmonar de 21 mm de diámetro. Corazón de tamaño normal, con relación VD/VI < 1. En el arco aórtico se observa un tronco común desde donde nace la arteria subclavia derecha y las arterias carótidas comunes, que nacen hacia distal a partir de un segundo tronco. La arteria subclavia izquierda tiene un origen caudal en el arco. Linfonodos paratraqueales superiores derechos aumentados de tamaño hasta 12 mm Árbol traqueo-bronquial principal permeable. Pulmones sin imágenes de condensación ni nódulos sospechosos. Superficies pleurales y pericardio sin alteraciones. Hernia hiatal por deslizamiento, con fondo gástrico ascendido al tórax. Esqueleto torácico sin lesiones destructivas. Alambres de esternotomía continuos.

Impresión diagnóstica:
Tromboembolía pulmonar segmentaria izquierda sin signos de sobrecarga ventricular. Linfonodos mediastínicos aumentados de tamaño. Hernia hiatal por deslizamiento.